Tomografía computada de tórax
Hallazgos: Árbol traqueo-bronquial principal permeable. Lesión sólida nodular intraluminal de 8 x 7 mm en relación a la pared anterior de la tráquea inferior, a aproximadamente 23 mm de la carina, de contorno lobulado, con calcificaciones puntiformes en la superficie y que no se modifica con la tos. Enfisema centrolobulillar confluente y paraseptal leve de predominio en lóbulos superiores. No se observa imágenes de condensación. Opacidades nodulares en vidrio esmerilado parcheadas peribroncovasculares en el lóbulo superior derecho, lóbulo medio y segmento basal anterior del lóbulo inferior derecho. Dos nódulos sólidos de 8 y 4 mm (198) del segmento lateral del lóbulo medio peribronquiolares. Nódulo de 3 mm en segmento superior del lóbulo inferior derecho (206). Dos placas pleurales parcialmente calcificadas en el lóbulo inferior derecho y una calcificación puntiforme pleural en el lóbulo superior derecho. Pericardio sin alteraciones. Corazón aumentado de tamaño a expensas de cavidades izquierdas, el VI con balonamiento apical y calcificaciones en los músculos papilares. Pequeñas calcificaciones en los velos de la válvula aórtica. Grandes vasos mediastínicos de calibre y trayecto conservado. Ateromatosis del arco aórtico y aorta descendente, con algunas placas calcificadas. No se observa adenopatías mediastínicas. Cambios degenerativos en columna dorsolumbar. No se observan lesiones óseas infiltrativas evidentes.
Impresión diagnóstica: Nódulo parietal traqueal distal de aspecto neoplásico, pudiera corresponder a papiloma. Pequeños focos de vidrio esmerilado pulmonares derechos, pudieran ser de origen inflamatorio. Nódulos pulmonares derechos de naturaleza indeterminada. Enfisema pulmonar. Dilatación de cavidades cardíacas izquierdas. Placas pleurales calcificadas derechas. Ateromatosis aórtica.